Tomografía computada de tórax

Hallazgos:
Árbol tráqueo-bronquial principal permeable. No se observa focos de condensación. Enfisema centrolobulillar y paraseptal bilateral de predominio en lóbulos superiores. Opacidades reticulares periféricas bilaterales, sin cambios con respecto a examen previo. No se identifica nódulos pulmonares de carácter sospechoso. Granulomas calcificados de segmentos basales posteriores de ambos lóbulos inferiores, sin cambios. Superficies pleurales y pericardio sin alteraciones. Corazón de tamaño normal. Grandes vasos mediastínicos de trayecto normal. Dilatación de la raíz de la aorta, porciones ascendente y descendente proximal de hasta 44 mm., sin cambios. No se observa linfonodos mediastínicos aumentados de tamaño. Linfonodos hiliares sin cambios. Esqueleto torácico sin lesiones traumáticas ni infiltrativas evidentes. Lesión esclerótica en el cuarto arco costal derecho, sin cambios.

Impresión diagnóstica:
Examen sin signos de diseminación torácica de primario conocido. Enfisema pulmonar. Dilatación de aorta torácica, sin cambios. Resto del examen sin cambios significativos.